TC de tórax

Descripción de hallazgos:
Árbol traqueo-bronquial principal permeable. Tubo endotraqueal con su extremo a 64 mm de la carina. Ha aumentado el compromiso atelectásico de ambos lóbulos inferiores y del segmento posterior del lóbulo superior derecho. Atelectasias subsegmentarias en ambos lóbulos superiores. Derrame pleural bilateral, laminar a derecha y de leve cuantía a izquierda. Corazón de tamaño normal. Pericardio sin derrame. Ateromatosis coronaria. Grandes vasos mediastínicos de trayecto y calibre normales. No se observa flap de disección, ni aneurismas ni hematomas intramurales. En especial no hay imágenes que sugieran hematomas en el mediastino. No se observa linfonodos mediastínicos aumentados de tamaño. Catéter venoso yugular derecho y catéter de hemodialisis yugular izquierdo, con sus extremos distales en vena cava superior. Sonda transesofágica con su extremo distal en el estómago. Esqueleto torácico sin lesiones traumáticas ni infiltrativas evidentes. Persiste sobredistensión vesicular. Engrosamiento parietal difuso de los segmentos visibles de colon, con hipercaptación de la mucosa.

Impresión diagnóstica:
Aumento del compromiso atelectásico de ambos lóbulos inferiores y del segmento posterior del lóbulo superior derecho. Derrame pleural bilateral, laminar a derecha y de leve cuantía a izquierda. Tubo endotraqueal en posición alta. Ateromatosis coronaria. Resto sin cambios.